Tomografía computada de tórax
Descripción de hallazgos: Árbol tráqueo-bronquial principal permeable. Pulmones adecuadamente insuflados, sin imágenes de condensación. Nódulo pulmonar de 3 mm parcialmente calcificado en el segmento apical del lóbulo superior derecho (imagen 25). Dos pequeños nódulos de 3 mm en los segmentos apical de lóbulo superior derecho y basal anteromedial del lóbulo inferior izquierdo (imágenes 23 y 109). Superficies pericárdicas y pleurales sin alteraciones. Corazón de tamaño normal. Grandes vasos mediastínicos de trayecto y calibre conservado. Tronco de la arteria pulmonar mide 22 mm. No se observa linfonodos mediastínicos aumentados de tamaño. Presencia de tejido tímico en mediastino anterior. Esqueleto óseo sin evidencias de lesiones traumáticas o destructivas.
Impresión: Pequeños nódulos pulmonares bilaterales de naturaleza indeterminada.